INFORME DE TC DE TÓRAX

DESCRIPCIÓN DE HALLAZGOS:
Se logra adecuado contraste a nivel de arteria pulmonar y ramas segmentarias. No se observan defectos de llene sugerentes de trombos. Arteria pulmonar a nivel de la bifurcación de calibre normal, mide 25mm Cámaras cardiacas de tamaño normal, sin desviación de septo y con relación VD/VI menor a 1. Aorta de calibre normal, con algunas calcificaciones parietales; mide 28mm en su porción ascendente y 23 mm. en la descendente. Árbol tráqueo-bronquial principal permeable, con tubo de traqueostomía in situ, cuyo extremo distal se sitúa a nivel de T4. Pulmones hipoinsuflados. Atelectasia del segmento lingular inferior. Paredes bronquiales engrosadas. Bronquiectasias cilíndricas en lóbulo medio. Impactación mucosa de bronquios subsegmentarios. Nódulo sólido de 4mm, de bordes definidos en segmento posterior de LSD. Lesión de aspecto cicatrizal en segmento apical ipsilateral, con calcificación central puntiforme. No se observa derrame pleural ni neumotórax. Linfonodo subcarinal calcificado de 11mm. Fracturas costales antiguas consolidadas.

IMPRESIÓN DIAGNÓSTICA:
Examen negativo para tromboembolismo pulmonar.